HALLAZGOS: Árbol tráqueo-bronquial principal permeable. Pulmones adecuadamente insuflados, sin imágenes de condensación. Nódulo pulmonar en el segmento anterior del lóbulo superior derecho, de 3 mm (imagen 52). Tenues opacidades en vidrio esmerilado basales izquierdas, posiblemente de origen hipoventilatorio. Superficies pleurales y pericárdicas sin alteraciones. Corazón de tamaño normal. Grandes vasos mediastínicos de calibre y trayecto conservados. Tronco de la arteria pulmonar mide 23 mm. No se observa linfonodos mediastínicos aumentados de tamaño. Esqueleto óseo sin lesiones traumáticas ni destructivas. Espondilosis dorsal.
IMPRESIÓN: Nódulo pulmonar derecho de naturaleza indeterminada.